Tomografía computada de tórax
Hallazgos: Tráquea y bronquios principales permeables. Nódulos centrolobulillares basales derechos, que tienden a confluir hacia el segmento basal posterior, asociado a relleno alveolar peribronquiolar, de aspecto inflamatorio - Infeccioso. No se observa derrame pleural. Pericardio sin alteraciones. Corazón de tamaño normal. Disminución de calibre de la vena braquiocefálica y de la vena yugular interna izquierda, posiblemente en contexto de trombosis crónica. Discreto aumento del diámetro de la aorta ascendente, mide hasta 41 mm de diámetro transverso. No se observan linfonodos mediastínicos aumentados de tamaño. No se observan lesiones destructivas ni infiltrativas de la columna dorsal.
Impresión diagnóstica: Nódulos centrolobulillares y relleno alveolar peribronquiolar basal derecho de aspecto inflamatorio - Infeccioso. Posible trombosis crónica de la vena braquiocefálica y vena yugular interna izquierda.